Informe de TC de tórax
Descripción de hallazgos: Tubo traqueal bien posicionado. Parénquima pulmonar de estructura normal. Opacidades de aspecto atelectásico basal posterior bilateral. Pequeño foco de vidrio esmerilado inespecífico en el lóbulo superior derecho. No se observa nódulos sospechosos. Grandes vasos de trayecto y calibre conservado. Corazón de tamaño normal. Pericardio sin alteraciones. Linfonodos hiliares y mediastínicos de tamaño normal.
Impresión diagnóstica: Opacidades atelectásicas bibasales.